Informe de TC de tórax

Hallazgos:
Examen técnicamente adecuado, con buena opacificación de la arteria pulmonar y sus ramas. No se observan defectos de llene en el árbol arterial pulmonar compatibles con trombos. Tronco de la arteria pulmonar de 22 mm de diámetro. Cámaras cardiacas de tamaño conservado, con relación VD/VI < 1. Grandes vasos mediastínicos sin alteraciones. No se observan linfonodos mediastínicos aumentados de tamaño. Superficies pleurales y pericardio sin alteraciones. Árbol traqueo-bronquial principal permeable. Algunas atelectasias subsegmentarias bibasales, sin imágenes de condensación ni nódulos. Esqueleto torácico sin lesiones traumáticas ni destructivas evidentes. Incidentalmente se observa neumoperitoneo.

Impresión diagnóstica:
Examen sin evidencias de tromboembolismo pulmonar.